TOMOGRAFÍA COMPUTADA DE TÓRAX
HALLAZGOS: Examen técnicamente adecuado, con buena opacificación de la arteria pulmonar y sus ramas. No se identifican signos categóricos de tromboembolismo pulmonar. Tronco de la arteria pulmonar de 27 mm de diámetro. Cámaras cardiacas de tamaño conservado, con relación VD/VI < 1. Grandes vasos mediastínicos de trayecto y calibre conservados. Linfonodos paratraqueales derechos y subcarinales de hasta 9 mm. No se observan linfonodos mediastínicos aumentados de tamaño en su eje menor. Superficies pleurales sin alteraciones. No se observa derrame pleural Pericardio fino. Árbol traqueo-bronquial principal permeable, con algunas secreciones en los bronquios principales. Engrosamiento de las paredes bronquiales de predominio hacia los lóbulos inferiores y tapones mucosos bronquiales bilaterales al mismo nivel. En los segmentos basales de ambos lóbulos inferiores se observa focos de condensación, asociado a pequeñas opacidades en vidrio esmerilado adyacentes, las cuales algunas de ellas se hacen más confluentes, constituyendo pequeñas condensaciones y algunos nódulos con morfología de árbol en brote, de mayor compromiso a derecha. No se observa lesiones óseas traumáticas ni infiltrativas.
IMPRESIÓN: Examen sin evidencias categóricas de tromboembolismo pulmonar. Focos de condensación y opacidades en vidrio esmerilado en los segmentos basales de ambos lóbulos inferiores sugerente de proceso inflamatorio infeccioso en evolución.